TOMOGRAFÍA COMPUTADA DE TÓRAX
HALLAZGOS: Tráquea y bronquios principales permeables. Aorta de trayecto y calibre normales. Tronco de la arteria pulmonar de calibre normal. Vena cava izquierda persistente que desemboca en seno coronario. No se observa linfonodos mediastínicos aumentados de tamaño. Escasas placas calcificadas en las paredes aórticas. Imagen sugerente de engrosamiento focal nodular en el esófago proximal por su borde izquierdo, de aproximadamente 11 milímetros de diámetro. distensión de esófago hacia distal, con contenido líquido. Cámaras cardíaca de tamaño normal. Pericardio fino.
IMPRESIÓN: Imagen sugerente de infarto nodular de esófago proximal. Se sugiere completar con endosonografía. Vena cava izquierda persistente.